Tomografía computada de tórax

Descripción de hallazgos:
Vía aérea principal permeable. No se observa focos de condensación ni nódulos pulmonares sospechosos. No se observa derrame pleural. Grandes vasos mediastínicos de calibre normal. Placas de ateroma calcificadas parietales aórticas, con compromiso del arco y de la aorta descendente. No se observa placas calcificadas significativas en la aorta ascendente. Corazón de tamaño normal. Calcificaciones en arterias coronarias. Linfonodos mediastínicos de tamaño normal. Esqueleto torácico sin lesiones destructivas.

Impresión diagnóstica:
Ateromatosis aortocoronaria.